Informe de TC de tórax
Descripción de hallazgos: Artefacto de movimiento lo que limita la calidad del examen. Incidentalmente se identifican defectos de llene parciales que comprometen las arterias pulmonares derecha e izquierda, que se extienden hacia las ramas lobares para lóbulo medio, ambos lóbulos inferiores que posteriormente se comprometen las ramas segmentarias basales bilaterales mayor izquierda. Estos trombos también se extienden hacia los segmentos apicales (y apicoposterior) de ambos lóbulos superiores. Arteria pulmonar principal de adecuado calibre mide hasta 23 mm de diámetro. Árbol traqueo-bronquial principal permeable. Pulmones poco insuflados. En el aspecto declive de los lóbulos inferiores y de la língula se expresa se identifican imágenes de condensación - Atelectasia. Superficies pleurales y pericardio sin alteraciones. Corazón de tamaño norma con adecuada relación con VD/VI y sin abombamiento del tabique interventricular Grandes vasos mediastínicos de trayecto y calibre normales. No se observan linfonodos mediastínicos aumentados de tamaño. Esqueleto torácico sin lesiones. Nódulo tiroideo derecho hipodenso imágenes lineales hiperdensas en su interior que pueden corresponder a vasos o calcificaciones.
Impresión: Tromboembolismo pulmonar de aspecto crónico que compromete las arterias pulmonares, ramas lobares y segmentarias bilaterales según lo descrito, sin signos de sobrecarga ventricular. Condensación - Atelectasia de ambos lóbulos inferiores y língula. Nódulo tiroideo derecho que se sugiere caracterizar dirigidamente forma diferida.